Tomografía computada de tórax

Hallazgos:
Vía aérea principal permeable. Pulmones sin imágenes de condensación ni nódulos sospechosos. Derrame pleural laminar bilateral. Grandes vasos mediastínicos de calibre conservado. Corazón de tamaño normal. No se observa derrame pericárdico. Placas de ateromatosis coronaria. Adenopatías axilares bilaterales de hasta 17 mm. No se observa lesiones óseas destructivas en el esqueleto torácico. Prótesis mamaria bilateral

Impresión:
Derrame pleural laminar bilateral. Adenopatías axilares. Ateromatosis coronaria.